DESCRIPCIÓN DE HALLAZGOS: Se obtiene contraste adecuado de la arteria pulmonar y sus ramas. Tronco de la arteria pulmonar de calibre normal, mide 28 mm. Se observa un defecto de llene a nivel de la rama ascendente de la arteria pulmonar derecha, que se extiende hacia la rama para el segmento anterior del lóbulo superior y otro a nivel de la rama interlobar que se extiende hasta la rama para el segmento basal posterior derecho. En el lado izquierdo existe un defecto de llene a nivel de la rama para el segmento basal lateral. Corazón de tamaño normal, con relación ventrículo derecho/ventrículo izquierdo menor que 1. Árbol tráqueo-bronquial principal permeable. Aorta y ramas principales permeables y de calibre normal. No se observa derrame pleural. No se observa linfonodos mediastínicos aumentados de tamaño. Bandas atelectasicas en los lóbulos inferiores.
IMPRESIÓN: Examen compatible con TEP bilateral sin signos de sobrecarga ventricular derecha.